Hallazgos: Árbol traqueo-bronquial principal permeable. No se observa focos de condensación. Pequeños nódulos pulmonares en segmentos apical y posterior del lóbulo superior derecho, língula y segmento basal lateral del lóbulo inferior izquierdo, varios de los cuales han aumentado de tamaño, a modo de ejemplo, el nódulo ubicado en la língula (imagen 156) medía 4 mm y ahora mide de 6 mm, el del segmento apical del LS derecho (imagen 21) aumentó de 3 a 5 mm y el basal lateral del LI izquierdo (imagen 218) creció de 2 a 4 mm. Resto de nódulos sin variaciones. No han aparecido otros nódulos ni derrame pleural. Pericardio sin alteraciones. Corazón de tamaño normal. Secuelas de trombosis venosa braquiocefálica derecha, ya descrita en exámenes previos. Restantes vasos mediastínicos de trayecto y calibre conservado. Calcificaciones parietales en aorta, vasos coronarios y supraaórticos. No se observa adenopatías mediastínicas, hiliares ni axilares. Esqueleto torácico sin lesiones traumáticas ni agresivas. Cambios degenerativos de la columna dorsal. Reservorio de quimioterapia en región pectoral derecha, con extremo distal del catéter en la vena cava superior. Deformidad de las partes blandas de la región pectoral derecha.
Impresión diagnóstica: Nódulos pulmonares bilaterales, varios de mayor tamaño. Resto sin cambios significativos.